TC DE TÓRAX

DESCRIPCIÓN DE HALLAZGOS:
Examen técnicamente adecuado, con buena opacificación de la arteria pulmonar y sus ramas. No se observa defectos de llene en el árbol arterial pulmonar compatibles con trombos. El tronco de la arteria pulmonar y sus ramas principales de calibre normal, miden hasta 26 mm. Cámaras cardiacas de tamaño conservado, con relación VD/VI < 1. Grandes vasos mediastínicos de trayecto y calibre normal. Árbol traqueo-bronquial principal permeable. No se aprecian imágenes de condensación. Escasos tenues focos de opacidad en vidrio esmerilado bilaterales y periféricos, más evidentes en el aspecto posterolateral de ambos lóbulos superiores y en base del pulmón derecho. Existe también un pequeño foco más central y algo redondeado en la língula. Nódulo calcificado de 3 mm en segmento anterior del LSI. Otro nódulo de 4 mm en la bifurcación de las bronquios del segmento apical derecho (Imagen 158), inespecífico. Linfonodo subaórtico de 10 mm, inespecífica. El resto de los linfonodos mediastínicos e hiliares menores de 10 mm. Superficies pleurales y pericardio sin alteraciones. En particular no se aprecia derrame pleural ni pericárdico. Esqueleto torácico sin lesiones de aspecto agresivo. Múltiples lesiones focales hepáticas con densidad liquida, la mayor de 30 mm, de aspecto quístico. Cálculo calcificado en vesícula biliar.

IMPRESIÓN DIAGNÓSTICA:
Examen sin evidencia de tromboembolismo pulmonar. Tenues opacidades en vidrio esmerilado periféricas en lóbulos superiores, língula y basales derechas que pueden ser de origen inflamatorio infeccioso. Dado contexto epidemiológico actual considerar sospechoso de neumonía covid19. Colecistolitiasis. Quistes hepáticos.